Informe de TC de tórax
Hallazgos: Árbol traqueo-bronquial principal permeable. No se observa imágenes de condensación ni nódulos sospechosos. Pequeño nódulo calcificado de 2 mm en segmento superior del LID, benigno. Superficies pleurales y pericardio sin alteraciones. Corazón de tamaño normal. Grandes vasos mediastínicos de trayecto y calibre normales. El tronco de la arteria pulmonar mide 25 mm. Fina placa de ateroma calcificada del arco aórtico. No se observa linfonodos mediastínicos aumentados de tamaño. Pequeña hernia hiatal por deslizamiento. No se observa lesiones óseas traumáticas ni infiltrativas.
Impresión: Pequeña hernia hiatal. Resto del examen sin hallazgos significativos.